TOMOGRAFÍA COMPUTADA DE TÓRAX
HALLAZGOS: Vía aérea principal permeable. Traqueostomía, bien posicionada. Se ha resuelto el neumotórax izquierdo. No se observa focos de condensación. Derrame pleural bilateral moderado, mayor a derecha, sin signos de loculación. Atelectasia de los lóbulos inferiores. Dos catéteres centrales izquierdos, uno con extremo en vena innominada y otro de doble lumen con extremo en vena cava superior. Pequeñas imágenes hipodensas en el lumen de vena braquiocefálica derecha y de vena cava superior, en relación al catéter, compatibles con trombos, no obstructivos. Se ha retirado los drenajes subxifoideos. No se observa colecciones mediastínicas ni derrame pericárdico. Tampoco adenopatías. Sonda enteral avanzada a abdomen. Resto del estudio sin cambios significativos.